TOMOGRAFÍA COMPUTADA DE TÓRAX
DESCRIPCIÓN DE HALLAZGOS: Examen técnicamente adecuado, con buena opacificación de la arteria pulmonar y sus ramas. No se observan defectos de llenado en el árbol arterial pulmonar compatibles con trombos. Tronco de la arteria pulmonar de calibre normal, mide 22 mm. Cámaras cardiacas de tamaño conservado, con relación VD/VI < 1. Aorta de calibre normal. Adenopatías hiliares bilaterales, paratraqueales derechas superiores e inferiores y subcarinales de hasta 19 mm en el hilio derecho. Superficies pleurales y pericardio sin alteraciones. Árbol traqueo-bronquial principal permeable. Masa pulmonar sólida de 8 cm de diámetro mayor rodeada de un halo en vidrio esmerilado, retráctil, compromete los segmentos posterior del lóbulo superior derecho y superior del lóbulo inferior derecho, presenta ubicación periférica, contornos lobulados, y invade el tejido adiposo extrapleural y en algunas zonas no hay claro plano de clivaje adiposo con la pared torácica por esta técnica. Pequeño nódulo pulmonar de 3 mm ubicado en el segmento anterior del lóbulo superior derecho (imagen 130) y otro nódulo de 5 mm ubicado en el segmento medial del lóbulo medio (imagen 180). Enfisema centrolobulillar moderado y paraseptal sustancial, bulas apicales de hasta 9 cm a izquierda. Esqueleto torácico sin lesiones de aspecto agresivo.
IMPRESIÓN: Examen sin evidencias de tromboembolismo pulmonar. Masa pulmonar derecha de aspecto neoplásico, concordante con antecedentes. Pequeños nódulos pulmonares derechos de naturaleza indeterminada. Adenopatías mediastínicas derechas e hiliares bilaterales. Enfisema pulmonar.